Descripción de hallazgos:
Árbol tráqueo-bronquial principal permeable. Calcificaciones parietales en el arco aortico y las coronarias. Linfonodos mediastínicos no mayores de 10 mm en el eje menor. Pulmones bien insuflados, sin imágenes de condensación ni nódulos. No se observa derrame pleural ni neumotórax. Corazón de tamaño normal, sin signos de derrame pericardico. Espondilosis dorsal asociado a fenómenos de atelectasia compresiva en el parénquima pulmonar adyacente.

Impresión:
Sin evidencias de lesión expansiva en mediastino Ateromatosis cálcica aortica y coronaria.